Tomografía computada de tórax
Hallazgos: Árbol traqueo-bronquial principal permeable. Parénquima pulmonar sin imágenes de condensación. Pequeño nódulo de 3 mm en segmento basal lateral del lóbulo inferior izquierdo, sin cambios respecto a TC previa. No se observan linfonodos mediastínicos aumentados de tamaño. Corazón de tamaño normal. Pericardio sin alteraciones. Grandes vasos mediastínicos de calibre y trayecto normal. Algunas calcificaciones parietales en el arco aórtico. No se observa derrame pleural. Nódulo tiroideo en el lóbulo derecho que mide 6 mm. Esqueleto torácico sin lesiones destructivas.
Impresión: Pequeño nódulo en el lóbulo inferior izquierdo de naturaleza indeterminada, sin cambios. Nódulo tiroideo derecho que se sugiere caracterizar con ecografía. Ateromatosis cálcica aórtica.